Antecedentes clínicos:
Cáncer de tiroides operado. Se cuenta con estudio de junio de 2015 para comparar.

Hallazgos:
Árbol traqueobronquial principal permeable. No se identifican focos de condensación. Ha aparecido al menos tres nódulos pulmonares sólidos de 3 mm, en los segmentos basal anterior del lóbulo inferior derecho (186), basal anteromedial del lóbulo inferior izquierdo (196 y 179) y basal posterior del mismo lóbulo (imagen 233). Otros pequeños nódulos menores de 2 mm en los lóbulos superiores. Pequeño nódulo de 3 mm lingular, ya presente en estudio previo, sin variaciones (imagen 136). Superficies pleurales y pericardio sin alteraciones. Corazón de tamaño normal. Grandes vasos mediastínicos de calibre y trayecto conservado. Linfonodo paratraqueal superior derecho de 6 mm en su eje menor, que no estaba presente en estudio previo. No se observa otros linfonodos aumentados de tamaño. No han aparecido lesiones óseas de aspecto agresivo. Espondilosis dorsal. Hemangiomas hepáticos, sin cambios.

Impresión diagnóstica:
Aparición de pequeños nódulos pulmonares bilaterales y de pequeña adenopatía paratraqueal superior derecha. Pequeño nódulo lingular, indeterminado, sin variaciones.